Informe de TC de tórax
Hallazgos: Se obtuvo opacificación adecuada del territorio de arteria pulmonar con inyección de contraste endovenoso. El tronco de la arteria pulmonar es de calibre normal (27 mm). No se demuestran defectos de llene en las ramas intrapulmonares. Venas pulmonares permeables. Aorta torácica de calibre normal con placas de ateroma parcialmente calcificadas en el arco, sin evidencias de placas ulceradas. Ateromatosis moderada de la aorta descendente. Corazón de tamaño normal, no observo alteraciones pericárdicas. No hay adenopatías mediastínicas. La tráquea y los bronquios principales permeables, no hay evidencias de enfermedad intersticial en el parénquima pulmonar, escasos focos de impactación mucosa distales en el lóbulo medio. No observo evidencias de enfisema. Llama la atención aumento de tamaño de la glándula tiroides, difuso.
Impresión: Sin evidencia de tromboembolismo pulmonar ni enfermedad intersticial. Escasas imágenes de impactación mucosa bronquial distal en lóbulo medio. Ateromatosis aórtica. Bocio.